Tomografía computada de tórax
Descripción de hallazgos: Árbol traqueo-bronquial principal permeable. Pulmones adecuadamente insuflados, sin imágenes de condensación. Nódulo sólido de 5.6 mm en el segmento superior del lóbulo inferior derecho (imagen 9, serie 4). Atelectasias subsegmentarias bibasales. Patrón de atenuación en mosaico difuso bilateral, de predominio bibasal, de aspecto hipoventilatorio. Superficies pleurales y pericardio sin alteraciones. Corazón de tamaño normal. Calcificaciones en las tres arterias coronarias (Ca Score 704, sobre percentil 90%). Grandes vasos mediastínicos de trayecto y calibre normales. Esclerosis cálcica de la válvula aórtica (Ca Score 402). Calcificaciones en cayado aórtico y aorta descendente. No se observa calcificaciones en la aorta ascendente. No se observa linfonodos mediastínicos aumentados de tamaño. Esqueleto torácico sin lesiones infiltrativas. Nódulo tiroideo derecho hipodenso de 14 mm.
Impresión diagnóstica: Esclerosis cálcica de la válvula aórtica. Ateromatosis aórtica. Calcificaciones coronarias, alto riesgo cardiovascular según índice de Agatson. Nódulo sólido pulmonar derecho, de naturaleza indeterminada.